Descripción de hallazgos: Se obtiene contraste adecuado de la arteria pulmonar y sus ramas. El tronco de la arteria pulmonar se observa de calibre normal. No se observa imagen sugerente de trombo hasta ramas segmentarias Cámaras cardíacas de tamaño normal. Ateromatosis cálcica aórtica. Arbol traqueobronquial permeable. No se observa focos de condensación pulmonar. Sonda trans esofágica avanzada hasta estómago.